TOMOGRAFÍA COMPUTADA DE TÓRAX
DESCRIPCIÓN DE HALLAZGOS: Árbol tráqueo-bronquial principal permeable. Grandes vasos mediastínicos de trayecto y calibre normal. Pulmones bien insuflados, persisten imágenes de fibrosis caracterizados por retículo periférico, bronquielectasias por tracción y áreas de panal de abeja en ambos campos pulmonares, de predominio periférico. No se observan nódulos. En el segmento lateral del lóbulo medio ha aparecido una opacidad focal no mayor de 15 mm de diámetro, de bordes mal definidos. No se observa derrame pleural. Se mantiene el numero y tamaño de las adenopatías mediastínicas descritas en examen previo. Corazón de tamaño normal.
IMPRESIÓN DIAGNÓSTICA: Adenopatias mediastinicas sin cambios. Enfermedad intersticial pulmonar difusa con elementos fibróticos sin variaciones respecto a examen previo. Aparición de opacidad focal en el lóbulo medio cuya naturaleza no es posible precisar, posiblemente inflamatorio / infeccioso.